Tomografía computada de tórax
Descripción de hallazgos: Árbol tráqueo-bronquial principal permeable. Engrosamiento difuso de la pared bronquial y lesión nodular en la pared del bronquio fuente izquierdo, no evidente en el estudio previo. Patrón en mosaico bilateral inespecífico, sin cambios. En relación a atelectasia cicatricial del segmento posterior del LSD se observan nuevas bronquiolectasias, aparición de vidrio esmerilado y nódulo sólido de hasta 6 mm de diámetro (imagen 30). En el segmento superior del LID se observa una opacidad focal mal delimitada de 14 mm de diámetro Resto de nódulos calcificados y sólidos sin cambios respecto al examen previo. Atelectasia cicatricial del segmento basal posterior del LII sin cambios. No se observa derrame pleural. Pericardio sin alteraciones. Linfonodos mediastínicos calcificados, sin cambios. Corazón de tamaño normal. Tronco de arteria pulmonar mide 33 mm de diámetro. Ateromatosis de la aorta, arterias coronarias y troncos supra-aórticos. Calcificaciones válvula aórtica y anillo mitral. Cambios degenerativos de la columna dorsal. Esqueleto óseo sin lesiones de aspecto agresivo. En imágenes visibles de abdomen se observa parcialmente, una masa renal izquierda, exofítica de hasta 4.5 cm de diámetro aproximadamente.
Impresión: Opacidad pulmonar focal en LID no presente en estudio previo que se sugiere controlar en 3 meses. Vidrio esmerilado y pequeño nódulo en el LSD, no presente en el estudio previo, de origen inflamatorio. Pequeño engrosamiento nodular de la pared del bronquio fuente izquierdo que pude corresponder a secreción o lesión sólida. Resto sin cambios.